Tomografía computada de tórax

Hallazgos:
Enfermedad pulmonar difusa determinada por opacidades en vidrio esmerilado asociadas a reticulado intralobulillar, algunas zonas de engrosamiento septal y relleno alveolar en las regiones basales posteriores de predominio periférico y posterior, donde se asocia a bronquiectasias y bronquiolectasias. En el aspecto anterior de ambos pulmones presenta imágenes enfisematosas subpleurales. Atelectasia lobulo inferior derecho Tubo orotraqueal a 38 mm de la carina. Sonda enteral avanzada a abdomen. Traquea y bronquios principales permeables. Grandes vasos mediastínicos de trayecto y calibre normal. Derrame pleural bilateral, mayor a derecha. No se observa linfonodos mediastínicos aumentados de tamaño. Corazón de tamaño normal.

Impresión diagnóstica:
Vidrio esmerilado difuso e imágenes de relleno alveolar, asociado a reticulación y bronquiectasias como manifestación de cambios fibrosos del parénquima pulmonar, que sugiere la evolución de un SDRA o agudización de una enfermedad intersticial de base. Derrame pleural bilateral